Tomografía computada de tórax

Hallazgos:
Prótesis valvular aórtica y recambio de aorta ascendente. No se identifican signos de sangrado activo, pseudoaneurismas, ni colecciones mediastínicas. Disección aórtica que se extiende desde el arco aórtico hasta los segmentos abdominales visibles, con falso lumen permeable, sin signos de rotura inminente ni dilatación significativa. El tronco arterial braquiocefálico, la carótida común y la arteria renal izquierdas se originan del falso lumen, se encuentran permeables y no muestran signos de disección. La arteria subclavia izquierda se origina a partir del lumen verdadero, con disección en su origen, presentando flujo hacia sus segmentos distales. No se observa derrame pleural ni pericárdico. Corazón de tamaño normal. Vía aérea principal permeable. No se identifican focos de condensación ni nódulos pulmonares mayores de 6 mm. Persisten las bronquiectasias y cambios fibróticos en el segmento superior del lóbulo inferior izquierdo, sin cambios. No se observan linfonodos mediastínicos aumentados de tamaño. Alambres de esternotomía continuos. Pequeños elementos de densidad metálica en el mediastino superior, presentes en examen anterior. Esqueleto torácico sin lesiones traumáticas ni infiltrativas evidentes.

Impresión:
Disección aórtica con recambio valvular aórtico y de aorta ascendente, disección residual del arco aórtico hacia distal y del origen de la arteria subclavia izquierda permeables, sin cambios significativos con respecto a estudio previo.